TC de tórax
Hallazgos: Examen limitado por artefacto de movimiento respiratorio y estudio adquirido en espiración. Tráquea y bronquios fuentes permeables. Condensación y atelectasia parcial del lóbulo inferior derecho y total del lóbulo inferior izquierdo. Opacidades de relleno alveolar y en vidrio esmerilado de predominio peribroncovascular en los lóbulos superiores y lóbulo medio. Moderado derrame pleural bilateral. No se observa neumotórax. Tronco de la arteria pulmonar aumentado de calibre hasta 33 mm. Aorta torácica permeable y de calibre conservado, con placa de ateroma parietales mixtas, algunas de superficie irregular en aorta descendente. Corazón de tamaño normal. Linfonodos mediastínicos de tamaño conservado. Aumento de tamaño del lóbulo tiroideo izquierdo, con algunos nódulos parcialmente calcificados y extensión al mediastino superior. No se visualiza el lóbulo derecho. Catéter venoso yugular interno derecho con extremo insinuado en aurícula derecha. Sondas enterales con extremos infradiafragmáticos.
Impresión: Condensación y atelectasia de los lóbulos inferiores. Opacidades de relleno alveolar en lóbulo medio y lóbulos superiores. Moderado derrame pleural bilateral. Aumento de calibre del tronco de la arteria pulmonar. Ateromatosis cálcica aórtica. Bocio nodular endotorácico.